Hallazgos: Árbol traqueo-bronquial principal permeable. Opacidades micronodulares perihiliares derechas, de distribución perilinfática. Banda parenquimatosa densa en la língula y en el segmento basal posterior del LII. Superficies pleurales y pericardio sin alteraciones. Corazón de tamaño normal. Grandes vasos mediastínicos de trayecto y calibre normales. Adenopatías mediastínicas paratraqueales superiores e inferiores, paraaórticas y subcarinales, las mayores subcarinales de hasta 33 mm. Conglomerado de adenopatías hiliares de hasta 53 mm en su conjunto. Esqueleto torácico sin lesiones traumáticas ni infiltrativas evidentes.
Impresión: El conjunto de hallazgos es compatible con Sarcoidosis